TOMOGRAFÍA COMPUTADA DE TÓRAX

HALLAZGOS:
Tráquea y bronquios principales permeables. No se identifican imágenes de condensación ni nódulos pulmonares mayores 5 mm. Superficies pleurales y pericardio sin alteraciones. Grandes vasos mediastínicos de calibre y trayecto conservados. Corazón de tamaño normal. No se identifican linfonodos mediastínicos ni hiliares mayores de 10 mm. Algunos linfonodos axilares de morfología redondeada de hasta 7 mm, sin cambios. Esqueleto torácico sin lesiones de aspecto destructivo ni infiltrativo evidentes.

IMPRESIÓN:
Examen sin evidencias de diseminación al tórax de su enfermedad base.